TC de tórax
Hallazgos: Arbol traqueo bronquial de calibre normal, permeable. Vía venosa central ingresando por vena subclavia izquierda con extremo insinuándose en vena cava superior. Se observan dos tubos de drenaje a nivel del mediastino anterior emergiendo por región sub cifoidea. Cardiomegalia, asociada a leve derrame pleural, elementos densos a nivel de la válvula mitral y aórtica. Leve neumomediastino residual en el contexto de cirugía reciente, asociado también a leve cantidad de líquido en mediastino anterior, como cambios post quirúrgicos recientes. Alambre de esternotomía sin evidencias de rotura. Existe atelectasia de los segmentos basales asociada a leve derrame pleural bilateral. Aorta y arteria pulmonar de calibre y trayecto conservado. No se observan linfonodos mediastínicos aumentados de volumen.
Impresión: Control de cardiocirugía reciente con leve neumomediastino y líquido adyacente al sitio quirúrgico. Atelectasias bibasales asociadas a leve cantidad de derrame pleural. Cardiomegalia.